INFORME DE TC DE TÓRAX
HALLAZGOS: Artefactos de movimiento e hipoinsuflación que limitan la calidad del estudio. Tráquea y bronquios principales permeables. Algunas opacidades en vidrio esmerilado periféricas y peribronquiales en todos los lóbulos pulmonares, con pequeños focos de relleno alveolar hacia la periferia y base de los lóbulos inferiores. Superficies pleurales y pericardio sin alteraciones. Corazón de tamaño normal. Calcificación en el plano del anillo mitral y en vasos coronarios. Grandes vasos mediastínicos de trayecto y calibre normal. Calcificaciones parietales en aorta y en origen de vasos supraaórticos. Linfonodos mediastínicos menores de 10 mm. Esqueleto torácico sin lesiones infiltrativas evidentes. En abdomen se aprecian signos de daño hepático crónico y granulomas calcificados esplénicos.
IMPRESIÓN: Hallazgos descritos altamente sospechosos de Neumonía Covid 19. Ateromatosis aórtica y coronaria. Calcificación del anillo mitral Signos de daño hepático crónico.